TC de tórax

Hallazgos:
Opacificación aceptable de la arteria pulmonar y sus ramas. No se observan defectos de llene en el árbol arterial pulmonar compatibles con trombos. Tronco de la arteria pulmonar de 26 mm de diámetro. Cámaras cardiacas de tamaño conservado, con relación VD/VI < 1. Grandes vasos mediastínicos sin alteraciones. No se observan linfonodos mediastínicos aumentados de tamaño. No se observa derrame pleural ni pericárdico. Árbol traqueo-bronquial principal permeable. Disminución del volumen del lóbulo inferior izquierdo. Bronquiectasias cilíndricas en el segmentos superior y basales del lóbulo inferior izquierdo, y menor cantidad para segmento lingulares , con escaso contenido mucoso. No se observan imágenes de condensación ni nódulos sospechosos. Columna dorsal con cambios degenerativos.

Impresión diagnóstica:
Examen negativo para TEP. Bronquiectasias cilíndricas a izquierda .